Tomografía computada de tórax
Hallazgos: Arbol traqueo-bronquial permeable. Atelectasia y condensación del segmento lingular inferior, con broncograma aéreo. Pequeño foco de vidrio esmerilado en la língula. No se observan focos de condensación. Atelectasia subsegmentaria en el lóbulo medio. Granuloma calcificado en el LSI. Engrosamiento nodular pleural de 8 mm en relación al segmento superior del lóbulo inferior izquierdo, de aspecto no agresivo. Resto de superficie pleural y pericardio sin alteraciones. Grandes vasos mediastínicos de calibre y trayecto conservado. Tronco de la arteria pulmonar mide 20 mm. Ateromatosis parcialmente calcificada aórtica y de vasos supraaórticos. Corazón de tamaño conservado. Adenopatías mediastínicas, en el grupo paratraqueal inferior derecho de hasta 11 mm y en ventana aortopulmonar de hasta 10 mm. y en ambas regiones hiliares. El mediastino presenta aumento de la densidad del tejido adiposo y se observa imagen de partes blandas heterogéneo que se extiende a la región del hilio izquierdo, con retracción central en el lóbulo inferior izquierdo. Cambios degenerativos de columna dorsal. No se observan lesiones traumáticas ni sustitutivas del esqueleto torácico.
Impresión diagnóstica: Adenopatías hiliares y mediastínicas, asociado a proceso infiltrativo en el mediastino e hilio izquierdo y que parece extenderse hasta la língula. Lesión nodular pleural izquierda de aspecto no agresivo.